Tomografía computada de tórax
Hallazgos: Examen técnicamente adecuado, con buena opacificación de la arteria pulmonar y sus ramas. Defecto de llene parcial de rama subsegmetaria para el segmento apicoposterior del LSI. Tronco de la arteria pulmonar mide 32 mm, sin cambios. Grandes vasos permeables y de calibre normal. Placa de ateroma blanda en origen de arteria subclavia izquierda que determina estenosis de 50% aprox. Cámaras cardiacas de tamaño conservado, con relación VD/VI < 1. Vía venosa central derecha, con extremo distal en unión cavo-atrial sin cambios. Adenopatías paratraqueal inferior e hiliar derechas de similar tamaño. Se agregado leve derrame bilateral, de mayor cuantía. Pericardio sin alteraciones. Vía aérea central permeable. Dilataciones bronquiales de predominio a derecha. Secreciones endoluminales en bronquio intermedio derecho. Leve aumento de la extensión de los focos neumónicos, con predominio actual del componente condensante que determina leve distorsión de la arquitectura y disminución de volumen. Destaca distribución peribroncovascular de las condensaciones actuales, con marcado respeto subpleural en lóbulos inferiores, mayor en LID. Fracturas en uniones costocondrales del 4to a 6to arco costales a derecha y 5to y 6to a izquierda, no desplazadas. Resto sin cambios.
Impresión diagnóstica: Tromboembolismo pulmonar subsegmentario del LSI sin signos de sobrecarga derecha. Ha aumentado el derrame pleural, actualmente bilateral leve. Progresión del compromiso parenquimatoso pulmonar, de leve mayor extensión y predominio actual de las condensaciones. Fracturas en uniones costocondrales bilaterales no desplazadas. Resto sin cambios significativos.